Tomografía computada de tórax

Hallazgos:
Ascenso del hemidiafragma derecho con aspecto de una parálisis frénica. Foco de condensación en el segmento anterior del lóbulo superior derecho, compatible con neumonia. Atelectasia compresiva del lóbulo medio y banda atelectásica en el lóbulo inferior derecho. Nódulos pulmonares bilaterales, no calcificados, el mayor de ellos ubicado en el lóbulo superior derecho de 8 mm de diámetro, de aspecto tomográfico indeterminado. Grandes vasos de configuración y calibre normal. Ateromatosis aórtica. Corazón de tamaño normal. No se observan linfonodos hiliares o mediastínicos aumentados de tamaño.

Impresión diagnóstica:
Foco de condensación en el lóbulo superior derecho con aspecto de una neumonia. Nódulos pulmonares bilaterales de aspecto tomográfico indeterminado. Ascenso del hemidiafragma derecho con aspecto de una paralisis frénica. Ateromatosis aórtica.